Descripción de hallazgos: Árbol tráqueo-bronquial principal permeable. Los nódulos pulmonares descritos en el examen previo persisten de similar tamaño. No han aparecido nuevos nódulos. No se observan focos de condensación. Superficies pleurales y pericardio sin alteraciones. Corazón de tamaño normal. Grandes vasos mediastínicos de calibre y trayecto normales. No se observan linfonodos mediastínicos aumentados de tamaño. Esqueleto torácico sin evidencias de lesiones traumáticas ni destructivas.
Impresión: Nódulos pulmonares bilaterales de naturaleza indeterminada, estables en número y tamaño.